Tomografía computada de tórax

Hallazgos:
Tráquea y bronquios principales permeables. Engrosamiento bronquial difuso. No se identifican imágenes de condensación ni nódulos pulmonares sospechosos. Engrosamiento septal liso y del plano cisural, asociado a algunas áreas de atenuación en vidrio esmerilado de predominio en base pulmonar derecha, como signos congestivos. Leve derrame pleural derecho, de densidad líquida y con espesor de 16 mm. No se observa derrame pleural izquierdo. Asocia atelectasias subsegmentarias del lóbulo inferior derecho. Mínima cantidad líquido pericárdico. Corazón aumentado de tamaño, con dilatación de cavidades izquierdas. Defecto de llene intracavitario en región apical del ventrículo izquierdo de 15 mm. En orejuela izquierda se identifica falta de contraste hacia el aspecto más distal, que pudiera ser de origen artefactual o menos posiblemente por trombo. Extensas placas de ateroma en vasos coronarios, no visualizando paso de contraste en tercio proximal de la DA en este estudio no dirigido. Adelgazamiento parietal ventricular izquierdo con metaplasia grasa subendocárdica en ápex. Arteria pulmonar de calibre normal, que mide 28 mm. Aorta torácica de calibre normal, elongada, con numerosas placas ateromatosas hipodensas parcialmente calcificadas, identificando dos placas ulceradas en aorta descendente proximal y distal. Troncos supraaórticos de configuración habitual, con placas ateromatosas hipodensas parcialmente calcificadas con mayor compromiso de la arteria subclavia izquierda .Arteria vertebral izquierda con origen en cayado aórtico como variante anatómica. Múltiples linfonodos mediastínicos, no mayores de 10 mm. Linfonodo paratraqueal derecho calcificado. Esqueleto torácico sin lesiones destructivas ni infiltrativas evidentes. Leves cambios degenerativos de la columna dorsal. Alteración difusa en la densidad glandular tiroidea. Cambios postquirúrgicos de gastro-yeyuno anastomosis. Lesiones exofíticas hipodensas corticales en ambos riñones, posiblemente quísticas. En este estudio no dirigido se identifica la presencia de placas ateromatosas en vasos aórticos abdominales, no logrando visualizar paso de contraste en tercio distal de la arteria renal derecha.

Impresión:
Signos de congestión pulmonar. Leve derrame pleural derecho. Cardiomegalia con dilatación de cavidades izquierdas. Secuelas de infarto, con la presencia de un trombo intracavitario apical izquierdo. Enfermedad ateromatosa de vasos coronarios, con ausencia de contraste en territorio proximal de la DA que puede corresponder a oclusión. Se sugiere estudio dirigido. Ateromatosis aórtica y de vasos supraaórticos, con placas ulceradas en aorta descendente. Falta de paso del contraste en segmento distal de la arteria renal derecha, que pudiera ser por oclusión o bajo flujo. Se sugiere evaluar dirigidamente. Alteración difusa en la densidad glandular tiroidea ¿signos de tiroiditis?